TC de tórax
Descripción de hallazgos: Examen técnicamente adecuado, con buena opacificación de la arteria pulmonar y sus ramas. Defecto de llene hipodenso compatible con trombo en la arteria para el segmento basal lateral y defectos de llene parciales en la arteria para el segmento basal anteromedial del lóbulo inferior izquierdo y en la arteria para el segmento basal posterior del lóbulo inferior derecho. Tronco de la arteria pulmonar de 24 mm de diámetro. Cámaras cardiacas de tamaño conservado, con relación VD/VI < 1. Grandes vasos mediastínicos sin alteraciones. No se observan linfonodos mediastínicos aumentados de tamaño. Leve derrame pleural izquierdo. Foco de condensación asociado a áreas de vidrio esmerilado y atelectasia de los segmentos basales posterior y lateral del lóbulo inferior izquierdo. Bandas atelectásicas basales derechas. Árbol traqueo-bronquial principal permeable. Nódulo pulmonar sólido del segmento apical del lóbulo superior derecho de 5 mm. Enfisema pulmonar centroacinar bilateral, más prominente en la región apical derecha. Esqueleto torácico sin lesiones traumáticas ni infiltrativas evidentes. Pequeña hernia hiatal con leve ascenso del fondo gástrico.
Impresión: Tromboembolismo pulmonar agudo de los segmentos basales del LII y parcial en LID, sin signos de sobrecarga ventricular derecha. Foco de condensación de los segmentos basales del LII que pueden corresponder a un área de infarto pulmonar. Leve derrame pleural izquierdo. Nódulo pulmonar apical derecho de naturaleza indeterminada. Enfisema pulmonar leve. Pequeña hernia hiatal.